Tomografía computada de tórax

Antecedentes clínicos:
CA tiroides.

Descripción de hallazgos:
Incontables nódulos pulmonares bilaterales de distintos tamaños, de hasta 21 mm de diámetro, compatibles con metástasis. El mayor de ellos ubica en el lóbulo superior izquierdo (imagen 68). No se observan focos de condensación. Superficies pleurales normales, sin derrame. Aorta torácica de trayecto y calibre conservado, con placas de ateroma en el cayado y aorta descendente. Tronco de la arteria pulmonar de calibre normal. Corazón con prominencia de las cavidades derechas. Placas de calcio en arterias coronarias. No se observan adenopatías mediastínicas o hiliares. Estructura ósea aspecto conservado.

Impresión:
Metástasis pulmonares. Aterosclerosis aórtica y coronaria.